Descripción de hallazgos: Tráquea y bronquios principales permeables. No son visibles pequeños nódulos pulmonares lingulares pero ha aumentado de tamaño de la opacidad pulmonar periférica de base pleural, mide aproximadamente 27 mm versus 21 mm en tomografía previa y se asocia a leve engrosamiento pleural adyacente y pérdida del plano adiposo extrapleural con aparente extensión al plano muscular intercostal adyacente. El lóbulo superior izquierdo es de menor volumen. No se ha agregado derrame pleural. Corazón de tamaño normal. Calcificaciones en el plano valvular aórtico y en arterias coronarias. Arteria pulmonar de calibre conservado. Aorta de calibre normal, con placa de ateroma calcificadas parietales. Leve dilatación de arterias bronquiales. Catéter de quimioterapia con extremo distal en unión cavo atrial. El conglomerado de adenopatías hiliar izquierdo actualmente corresponde a un tejido con densidad partes blandas de márgenes mal definidos, hipovascular, que envuelve las estructuras broncovasculares hasta nivel del bronquio fuente, mide aproximadamente 54 mm en su diámetro mayor en el plano axial. Diminución de tamaño de adenopatía paraaórtica, de 11 mm en la actualidad siendo previamente de 13 mm. Se han agregado lesiones líticas destructivas, en arco anterior de 6ª costilla derecho. Secuela de fractura antigua y seudoartrosis en arco posterior del quinto arco costal derecho no visible en estudio previo. Persiste pequeña área radiolúcida en 7º arco costal derecho, sin cambios. Se han agregado lesiones líticas en séptimo y octavo cuerpo vertebral con fractura y pérdida de altura de dichos cuerpos vertebrales, leve compromiso del muro posterior y pequeño componente de partes blandas asociado. Persiste hemangioma en cuerpo vertebral de T6 Glándula tiroides de tamaño aumentado.
Impresión: Examen demuestra significativa disminución de tamaño de adenopatías mediastínicas y en hilio pulmonar izquierdo y resolución de los nódulos pulmonares lingulares. Aumento de tamaño de la opacidad pulmonar periférica lingular con aparente extensión a la pared torácica y aparición de lesiones óseas secundarias costales y en cuerpos vertebrales.